Tomografía computada de tórax

Hallazgos:
Examen técnicamente adecuado, con buena opacificación de la arteria pulmonar y sus ramas. No se observan defectos de llene en el árbol arterial pulmonar compatibles con trombos. Tronco de la arteria pulmonar de 28 mm de diámetro. Cámaras cardiacas de tamaño conservado, con relación VD/VI < 1. Pericardio sin alteraciones. Grandes vasos mediastínicos de trayecto conservado. Ateromatosis calcificada aórtica, supra aórtica y vasos coronarios. Adenopatías parcialmente calcificadas paratraqueal baja y subcarinal. No se observa derrame pleural. Tráquea y bronquios principales permeables. Extenso compromiso parenquimatoso pulmonar bilateral caracterizado por múltiples focos de condensación, que comprometen casi la totalidad de los lóbulos inferiores y algunas opacidades nodulares en vidrio esmerilado en los lóbulos superiores. Gruesas calcificaciones en el lóbulo superior derecho y medio.

Impresión:
Examen sin evidencias de tromboembolismo pulmonar. Múltiples focos de condensación en forma bilateral que comprometen casi la totalidad de los lóbulos inferiores, sugerente de neumonia multifocal. Adenopatías mediastínicas parcialmente calcificadas y gruesas calcificaciones pulmonares a derecha, inespecíficas. Plantean el diagnóstico diferencial entre enfermedad granulomatosa y amiloidosis. Ateromatosis calcificada aórtica, supra aórtica y coronaria.